Informe de TC de tórax

Descripción de hallazgos:
Aorta torácica permeable. No se observa flap de disección, hematoma intramural ni cambios inflamatorios periaórticos. Dilatación aneurismática de la porción ascendente desde la raíz aórtica con un diámetro máximo de 54 mm. La aorta ascendente distal de calibre normal, mide 37 mm. Válvula aórtica tricúspide. Orígenes de arterias coronarias y troncos supraaórticos permeables. Placas ateromatosa parcialmente calcificadas en aorta descendente no obstructivas Medidas de la aorta (en mm): Segmento Medida Anillo valvular aórtico 30 Porción sinusal 54 Aorta ascendente 40 Aorta ascendente distal 37 Arco aórtico transverso 31 Istmo 28 Aorta descendente 31 Tronco de la arteria pulmonar de 29 mm de diámetro. Dilatación del VI. No visualizo derrame pericárdico. Calcificaciones en arterias coronarias. No se identifican adenopatías mediastínicas ni hiliares. No se visualiza derrame pericárdico. Tráquea y bronquios principales permeables. No se visualiza imágenes de condensación ni nódulos.

Impresión diagnóstica:
Aneurisma de aorta ascendente, mayor en la raíz aórtica. Dilatación ventricular izquierda. Aterosclerosis aórtica y coronaria.